Hallazgos:
Árbol traqueo-bronquial principal permeable. No se observan imágenes de condensación ni nódulos de carácter sospechoso, en estas adquisiciones en espiración. Nódulo de 4 mm en el segmento anterior del lóbulo superior derecho (imagen 141). Mínimo enfisema centrolobulillar en el lóbulo superior derecho y en la língula. Superficies pleurales y pericardio sin alteraciones. Corazón y globalmente aumentada de tamaño, con relación VD/VI < 1. Grandes vasos mediastínicos de calibre conservado, con placas de ateromas en el arco aórtico y origen de los vasos supraaórticos. No se observan linfonodos mediastínicos aumentados de tamaño. Linfonodos subcarinales calcificados. Esqueleto torácico sin lesiones traumáticas ni infiltrativas evidentes. Nódulo hipodenso en el aspecto posterior del lóbulo tiroideo derecho, de 4 mm.

Impresión:
Nódulo en el lóbulo superior derecho, de naturaleza indeterminada. Mínimo enfisema pulmonar centrolobulillar. Ateromatosis aórtica. Nódulo tiroideo derecho.